Informe de TC de tórax
Hallazgos: Artefacto por movimiento respiratorio. Aorta torácica de calibre conservado, sin flap de disección ni hematoma intramural. Placas de ateroma parcialmente calcificadas en arco aórtico, aorta descendente, troncos supraaórticos y arterias renales, sin estenosis significativa. Orígenes de troncos supraaórticos, arterias coronarias, tronco celíaco, arterias mesentéricas superior e inferior y arterias renales permeables. Tronco de la arteria pulmonar de 28 mm de diámetro. Corazón de tamaño normal. No identifico derrame pericárdico. Extensa calcificación del anillo de la válvula mitral. Calcificaciones en arterias coronarias descendente anterior y circunfleja. Vía aérea principal permeable. No se identifica focos de condensación ni nódulos sospechosos. No se observa linfonodos mediastínicos mayores de 10 mm. Fracturas costales de arcos anteriores de aspecto no reciente. Resto del esqueleto torácico sin lesiones traumáticas ni destructivas. Cortocircuito espleno - renal izquierdo, de 6 mm de diámetro. Divertículos de colon, sin signos de complicación. Pequeña calcificación en el tejido adiposo del hipocondrio izquierdo, inespecífica. Pequeño quiste cortical renal izquierdo. Lesiones focales hepáticas hipodensas muy pequeñas, no caracterizables por este método.
Impresión diagnóstica: Sin evidencia de disección aórtica. Ateromatosis parcialmente calcificada de la aorta, vasos supraaórticos y coronarias. Shunt esplenorrenal. Diverticulosis de colon.